TC de tórax

Hallazgos:
Se observa múltiples defectos de llene a nivel vascular pulmonar arterial, siendo el más evidente a nivel de la rama interlobar de la arteria pulmonar derecha, el cual presenta obliteración completa de su lumen. Hay otros defectos de llene intraluminales en las ramas lobar superior derecha y en la rama subsegmentaria lateral de la rama inferior de la arteria pulmonar izquierda. En los segmentos pulmonares basal posterior y basal lateral derecho se observa opacidades en vidrio esmerilado y focos de condensación con base pleural, con espacios aéreos en su interior. Existe otro foco de vidrio esmerilado a nivel pulmonar basal izquierdo. Tronco de la arteria pulmonar de 25 mm de diámetro. Cámaras cardiacas de tamaño conservado, con relación VD/VI menor a 1. Aorta y venas pulmonares sin alteraciones. No se observan linfonodos mediastínicos aumentados de tamaño. Superficies pleurales y pericardio sin alteraciones. Árbol traqueo-bronquial principal permeable. Esqueleto torácico sin lesiones. Catéter venoso central con extremo distal en vena cava superior.

Impresión diagnóstica:
Hallazgos compatibles con tromboembolismo pulmonar de aspecto reciente bilateral que compromete las arterias interlobar derecha, lobar superior derecha y rama segmentaria lateral del lóbulo inferior izquierdo. Focos de condensación basal posterior y lateral derechos sugerentes de infartos pulmonares. No se observan signos de sobrecarga de cavidades derechas.